Informe de TC de tórax
Descripción de hallazgos: Tráquea y bronquios principales permeables, de calibre conservado. Densidades reticulares intralobulillares asociadas a bronquiolectasias por tracción en ambos pulmones, de distribución cortical y con ligero predominio de las bases. Escasas imágenes de panal en la corteza de los lóbulos inferiores. No se observa condensación ni nódulos mayores de 3 mm. Estructuras vasculares permeables de calibre conservado. Calcificaciones parietales aórticas. Corazón de tamaño normal. No se observan linfonodos aumentados de tamaño. No se observa derrame pleural.
Impresión: Signos de enfermedad pulmonar difusa, con elementos de fibrosis, con patrón posible UIP (patrón que también puede verse en neumonitis por hipersensibiildad crónica).